Tomografía computada de tórax

Hallazgos:
Árbol tráqueo-bronquial principal permeable. Grandes vasos mediastínicos de trayecto y calibre normal. Corazón de tamaño normal. No se observa linfonodos mediastínicos aumentados de tamaño ni desviación de estructuras mediastínicas de la línea media. Pulmon derecho bien insuflado, sin sombras de condensación ni nódulos. Leve neumotórax izquierdo, asociado a algunas pequeñas bulas de hasta 14 mm en el vértice izquierdo. No se observa derrame pleural. Tampoco neumotórax a derecha.

Impresión:
Leve neumotórax asociado a pequeñas bulas a izquierda.